TC de tórax
Descripción de hallazgos: Árbol tráqueo-bronquial principal permeable. Grandes vasos mediastínicos de trayecto y calibre normal. Calcificaciones parietales en el tronco arterial braquiocefálico derecho. No se observa linfonodos mediastínicos mayores de 1 cm. de diámetro en el eje menor. Nódulo completamente calcificado en el segmento superior del lobulo inferior izquierdo, de 3 mm de diámetro. Nódulo de 3 mm de diámetro en el segmento superior del lóbulo inferior derecho. Nódulo de 3,5 mm de diámetro en el segmento lateral del lobulo medio. Nódulo de 2 mm de diámetro en el segmento apical del lobulo superior derecho. Nódulo de 3,5 mm de diámetro, con atenuación en vidrio esmerilado en el segmento apical del lobulo superior derecho. Finos tractos lineales de aspecto residual en el lobulo medio y língula. No se observa derrame pleural. Corazón de tamaño normal.
Impresión: Pequeños nódulos pulmonares de naturaleza indeterminada. Granuloma calcificado en el lobulo inferior derecho.